Informe de TC de tórax
Hallazgos: Nódulo del segmento basal anterior del lóbulo inferior derecho adyacente al plano cisural, en el presente control mide 4 mm, ha disminuido discretamente de tamaño. Nódulo del segmento basal lateral del lóbulo inferior izquierdo en el presente control mide 4,7 mm (en el control anterior medía 5 mm). Persisten signos de linfangitis carcinomatosa en lóbulos inferiores sin variación. Persiste un linfonodo aumentado de tamaño en el hilio pulmonar derecho, que mide 8 mm y no ha variado significativamente. Persiste mínimo derrame pericárdico especialmente en recesos superiores, asociado a un aumento difuso de la densidad del tejido adiposo mediastínico, sin variación. Aorta elongada y tortuosa. No observo derrame pleural. No observo nuevas lesiones pulmonares.
Impresión diagnóstica: Control de neoplasia diseminada, no observo variaciones significativas de las lesiones pulmonares que se controlan.